Tomografía computada de tórax

Hallazgos:
Árbol traqueo-bronquial principal permeable. Pequeños nódulos en la pared traqueal anterolateral derecha, sin cambios respecto a estudio previo. Impactaciones mucosas en la vía aérea distal del pulmón derecho. Pulmones sin focos de condensación. Ha aparecido un nódulo en vidrio esmerilado de 11 mm en el segmento anterior del lóbulo superior derecho (156), otro similar más pequeño en el mismo segmento (161) de 7 mm. No se observa derrame pleural. Corazón de tamaño normal. No se aprecia derrame pericárdico. Grandes vasos mediastínicos de trayecto y calibre normales. Leve dilatación de arterias bronquiales. No se observa linfonodos mediastínicos aumentados de tamaño. Esqueleto torácico sin lesiones.

Impresión:
Aparición de dos nódulos en vidrio esmerilado en el lóbulo superior derecho, de naturaleza indeterminada. Se sugiere controlar en tres a seis meses.